Descripción de hallazgos:
Tráquea y bronquios principales de calibre normal, permeables. Persiste nódulo subpleural de 2 mm en lóbulo inferior derecho, sin variación de tamaño. No se han agregado nuevas lesiones nodulares pulmonares ni áreas de condensación. Rebordes pleurales lisos. Corazón de tamaño normal. Arteria pulmonar de calibre conservado. Aorta calibre y trayecto normales. Catéter de quimioterapia subclavio derecho con extremo distal en aurícula derecha. No se han agregado adenopatías en mediastino ni retrocrurales. Anastomosis esófago-enteral sin masas adyacentes. No se han agregado lesiones óseas.

Impresión diagnóstica:
Pequeño nódulo pulmonar en lóbulo inferior derecho, estable. No hay variaciones significativas respecto del control previo.